Informe de TC de tórax

Descripción de hallazgos:
Árbol traqueo-bronquial principal permeable. No se observa focos de condensación ni nódulos pulmonares sospechosos. Superficies pleurales y pericardio sin alteraciones. Corazón de tamaño normal. Grandes vasos mediastínicos de calibre conservado. No se observa adenopatías mediastínicas, hiliares ni axilares. Reservorio de quimioterapia en región pectoral derecha, con extremo distal en vena cava superior. Pequeño nódulo hipodenso tiroideo izquierdo, sin cambios No se identifican lesiones óseas de carácter agresivo. Espondilosis dorsal.

Impresión:
Examen sin evidencias de diseminación torácica.